HALLAZGOS: Árbol traqueo-bronquial principal permeable. Pulmones sin nódulos sospechosos. Extensos focos parcheados de opacidades en vidrio esmerilado bilaterales de predominio periférico posterior e inferior, algo mayores a derecha, asociado a engrosamiento septal con patrón en empedrado y a pequeños focos de condensación en segmentos basales de los lóbulos inferiores. Atelectasia de aspecto crónico del lóbulo medio. Superficies pleurales y pericardio sin alteraciones. Corazón de tamaño normal. Grandes vasos mediastínicos de trayecto y calibre normales. Ateromatosis parcialmente calcificada del arco aórtico y vasos supraaórticos. Linfonodos subcarinales de hasta 12 mm en el eje menor, restantes linfonodos mediastínicos e hiliares no mayores de 10 mm. Esqueleto torácico sin lesiones infiltrativas ni traumáticas.
IMPRESIÓN DIAGNÓSTICA: Hallazgos tomográficos altamente sugerentes de neumonía por COVID-19. Pequeñas adenopatías subcarinales. Atelectasia del lóbulo medio. Ateromatosis aórtica y de vasos supraaórticos.